INFORME DE TC DE TÓRAX

DESCRIPCIÓN DE HALLAZGOS:
Examen técnicamente adecuado, con buena opacificación de la arteria pulmonar y sus ramas. No se observan defectos de llene en el árbol arterial pulmonar compatibles con trombos. Tronco de la arteria pulmonar de 29,5 mm de diámetro. Cámaras cardiacas de tamaño conservado, con relación VD/VI < 1. Grandes vasos mediastínicos sin alteraciones. Ateromatosis cálcica aórtica y en el tercio proximal de la arteria subclavia izquierda. No se observan linfonodos mediastínicos aumentados de tamaño. No se observa derrame pleural ni pericárdico. Árbol traqueo-bronquial principal permeable. Con engrosamiento de las paredes de los bronquios segmentarios bilaterales. Pulmones poco insuflados, no se observan focos de condensación ni nódulos mayores a 6 mm. En el lóbulo superior derecho, principalmente en su segmento posterior y en el segmento superior del lóbulo inferior ipsilateral se identifican algunos nódulos centrolobulillares asociados a opacidades en vidrio esmerilado. Quiste de contenido aéreo pulmonar derecho. Bandas atelectásicas subsegmentarias mayores a izquierda. Columna dorsal con cambios degenerativos multisegmentarios.

IMPRESIÓN DIAGNÓSTICA:
Examen negativo para TEP. Foco de bronquiolitis respiratoria de en el LSD de probable origen Infeccioso. Atelectasias subsegmentarias bilaterales mayores a izquierda. Ateromatosis aórtica y tercio proximal de la subclavia izquierda.